TC de tórax

Descripción de hallazgos:
Árbol traqueo-bronquial principal permeable. No se observa foco de condensación. Nódulos y micronódulos pulmonares poco definidos en vidrio esmerilado bilaterales de hasta 4 mm, de distribución centrolobulillar, que comprometen todos los segmentos pulmonares de forma homogénea, casi todos peribronquiolares. Nódulo calcificado de 7 mm en segmento posteroapical del LSI, benigno. No se observa nódulos sospechosos Superficies pleurales sin alteraciones. Corazón de tamaño normal. Moderado derrame pericárdico. Grandes vasos mediastínicos de trayecto y calibre normales. Placas de ateroma calcificadas aórticas. No se observa linfonodos mediastínicos aumentados de tamaño. Linfonodos subcarinales e hiliares derechos calcificados. Esqueleto torácico sin lesiones traumáticas ni infiltrativas evidentes.

Impresión diagnóstica:
Patrón nodular centrolobulillar bilateral, inespecífico. Considerar entre los diagnósticos diferenciales colagenopatía y enfermedad por inhalación. Moderado derrame pericárdico. Ateromatosis cálcica aórtica.